HALLAZGOS:
Examen técnicamente adecuado, con buena opacificación de la arteria pulmonar y sus ramas. No se observan defectos de llene en el árbol arterial pulmonar compatibles con trombos. Tronco de la arteria pulmonar de 25 mm de diámetro. Cámaras cardiacas de tamaño conservado, con relación VD/VI < 1 y signos de by-pass aorto-coronario. Grandes vasos mediastínicos de calibre normal. Ateromatosis calcificada aortocoronaria y de vasos supraaórticos. No se observan linfonodos mediastínicos aumentados de tamaño. Superficies pleurales y pericardio sin alteraciones. Vía aérea principal permeable. No se observan imágenes de condensación ni nódulos pulmonares sospechosos. Esqueleto torácico sin lesiones de aspecto agresivo. Alambres de esternotomía continuos.

IMPRESIÓN DIAGNÓSTICA:
Sin evidencia de tromboembolismo pulmonar. Ateromatosis aortocoronaria y de vasos supraaórticos.